Hallazgos:
Arbol tráqueo bronquial principal permeable. Se observa en la pared lateral traqueal inferior derecha inmediatamente sobre la bifurcación bronquial principal una pequeña deformidad de la pared derecha con calcificacion lineal asociada, sin estenosis significativa. Pulmones adecuadamente insuflados, sin imágenes de condensación. Pequeña banda de aspecto atelectásico en el lóbulo medio asociada a pequeñas bronquiectasias a ese nivel. No hay nódulos pulmonares mayores a 4 mm. Corazón de tamaño normal. Superficies pleurales y pericardios sin alteraciones. Grandes vasos mediastínicos de trayecto y calibre normal. El tronco de la arteria pulmonar mide 24 mm, la aorta ascendente 38 mm. y la descendente 25 mm. No se observa linfonodos mediastínicos aumentados de tamaño. Esqueleto torácico sin lesiones significativas para consignar.

Impresión:
Pequeña deformidad traqueal distal parcialmente calcificada, posiblemente residual. Banda atelectásica del lóbulo medio.